Informe de TC de tórax

Hallazgos:
Secreciones en tráquea y bronquios principales, con oclusión completa del bronquio lobar inferior izquierdo. Tubo endotraqueal a 26 mm de la carina. Atelectasia completa del lóbulo inferior izquierdo. Foco de condensación en el segmento basal posterior del lóbulo inferior derecho. Nódulos centrolobulillares, varios con distribución en "árbol en brote" en el lóbulo inferior derecho y otros mal definidos en el segmento posterior del lóbulo superior derecho. Persiste patrón micronodular bilateral de distribución miliar. Han aparecido pequeños quistes pulmonares pared fina, no mayores de 10 mm, de predominio lóbulos superiores. Leve derrame pleural izquierdo. Se ha instalado catéter venoso yugular derecho con extremo distal en vena cava superior. Catéteres venosos centrales de inserción periférica derecho e izquierdo sin cambios. Sonda enteral avanzada a abdomen. Corazón y grandes vasos de aspecto normal. Signos de edema del tejido adiposo subcutáneo de la pared toracoabdominal. Líquido peritoneal perihepático y periesplénico leve. Burbujas aisladas de gas en el peritoneo. Esqueleto torácico sin lesiones destructivas.

Impresión diagnóstica:
Foco de condensación en lóbulo inferior derecho y signos de bronquiolitis infecciosa en lóbulos superior e inferior derecho. Atelectasia lobar inferior izquierda, con signos de obstrucción bronquial por secreciones. Patrón micronodular bilateral compatible con diseminación miliar. Aparición de pequeños neumatoceles bilaterales. Leve derrame pleural izquierdo.